Descripción de hallazgos:
Árbol traqueo-bronquial principal permeable. Extenso compromiso fibrótico pulmonar bilateral, de predominio en lóbulos inferiores, homogéneo, caracterizado por extensas bronquiectasias por tracción, leve vidrio esmerilado y engrosamiento septal liso bilateral, mayor en los ápices, que ha aumentado respecto examen previo, apareciendo áreas de panalización en lóbulos inferiores. Engrosamiento pleuroparenquimatoso apical bilateral. Se observa resolución de imágenes de condensación visualizadas en estudio previo. No se observa nódulos de aspecto sospechoso. Superficies pleurales y pericardio sin alteraciones. Corazón de tamaño normal. Extensa ateromatosis cálcica coronaria. Grandes vasos mediastínicos de trayecto y calibre normales. Escasas placas ateromatosas calcificadas del arco aórtico, aorta descendente y subclavia izquierda. Linfonodos mediastínicos prevasculares, paratraqueales superiores derechos y subcarinales, de hasta 9 mm de diámetro menor. Esqueleto torácico sin lesiones traumáticas ni infiltrativas evidentes.

Impresión diagnóstica:
Progresión de enfermedad pulmonar difusa fibrosante, por sus características puede corresponder a una NSIP fibrosa o a una UIP. Ateromatosis cálcica aortocoronaria.